Informe de TC de tórax

Hallazgos:
Árbol tráqueo-bronquial principal permeable. Grandes vasos mediastínicos de trayecto y calibre normal. Enfisema centrolobulillar moderado. Extensa condensación en segmento apicoposterior del LSI con cavitación de 53 x 39 mm, asociada a áreas de vidrio esmerilado adyacente. También hay leve condensación en el segmento superior del LII, donde se observan además imágenes nodulares con morfología de árbol en brote. Nódulos pulmonares derechos de 5 mm en lóbulo medio y superior. Linfonodos mediastínicos paratraqueales levemente aumentados de tamaño Corazón de tamaño normal.

Impresión:
Condensación cavitada del LSI, asociada a signos de compromiso inflamatorio de la vía aérea distal. Sus características no son específicas, sin embargo puede corresponder a una TBC